Tomografía computada de tórax

Hallazgos:
Árbol traqueo-bronquial principal permeable. En el segmento posterior del lóbulo superior derecho se observan opacidades lineales mal definidas. Banda atelectásica basal izquierda. Dos nódulos de hasta 5 mm en el segmento apicopostarior del LSI. Leve derrame pleural derecho. No se observa derrame pericárdico. Corazón de tamaño normal. Grandes vasos mediastínicos de trayecto normales. Tronco de la arteria pulmonar mide 30 mm. No se observan linfonodos mediastínicos aumentados de tamaño. Esqueleto torácico con cambios degenerativos multisegmentarios.

Impresión diagnóstica:
Banda atelectásica basal izquierda. Nódulos pulmonares en el LSI de aspecto indeterminado. Derrame pleural derecho laminar.